Tomografía computada de tórax

Descripción de hallazgos:
Árbol tráqueo-bronquial principal permeable. Grandes vasos mediastínicos de trayecto y calibre normal. Pulmones bien insuflados, sin imágenes de condensación. Nódulo calcificado de 2 mm, en el segmento apical del lóbulo superior derecho (imágenes 60 y 61), de carácter inespecífico, sin cambios con respecto a estudio previo. No se observa derrame pleural. No se observa linfonodos mediastínicos aumentados de tamaño. Corazón de tamaño normal. Cálculo en la vesícula, de aproximadamente 17 mm. Disminución difusa de la densidad del hígado.

Impresión diagnóstica:
Estudio sin evidencia de alteración del parénquima pulmonar o adenopatías mediastínicas. Colelitiasis. Esteatosis hepática.